INFORME DE TC DE TÓRAX

HALLAZGOS:
Traquea y bronquios principales permeables con tubo endotraqueal a nivel de la carina Se observan algunas adenopatías pretraqueales e hiliares bilaterales de predominio derecho Campos pulmonares con múltiples focos de condensación con broncograma aereo que predominan en los segmentos posteriores de ambos lóbulos inferiores y superiores asociados a compromiso en vidrio esmerilado de distribución periférica difusa mas acentuado en lóbulo medio. No se observa derrame pleural. Corazón de tamaño normal.